DESCRIPCIÓN DE HALLAZGOS: Árbol traqueo-bronquial principal permeable. Pulmones bien insuflados, se observa persistencia de pequeño foco de condensación lingular izquierdo acociado a impactacion mucosa en bronquios correspondientes. Nódulo de 5 mm ubicado en segmento apicoposterior izquierdo. Se observan algunas opacidades nodulares y reticulares, algunas en vidrio esmerilado en lóbulo superior derecho, presentes en estudios previos, sin variaciones significativas. Superficies pleurales y pericardio sin alteraciones. No se observan signos de neumotórax. Corazón de tamaño normal. Grandes vasos mediastínicos de trayecto y calibre normales. Se observan placas de ateroma calcificado intraparietales aórticos y de arterias coronarias No se observan linfonodos mediastínicos aumentados de tamaño. Secuelas de fracturas costales múltiples desde el 3º al 10º arcos costales izquierdos.
IMPRESIÓN DIAGNÓSTICA: Pequeño foco de condensación lingular probablemente en contexto de neumonía organizada. Nódulo pulmonar izquierdo de naturaleza indeterminada estable. Opacidades en vidrio esmerilado en LSD, inespecíficas. Ateromatosis cálcica aórtica y de arterias coronarias. Secuelas de fracturas costales izquierdas múltiples.